Tomografía computada de tórax

Descripción de hallazgos:
Tráquea y bronquios principales permeables y de calibre normal. No se observan focos de condensación ni nódulos pulmonares. Grandes vasos de configuración y calibre conservado. Ateromatosis aórtica. Corazón de tamaño normal. No se observan linfonodos hiliares o mediastínicos aumentados de tamaño. Ascenso gástrico retroesternal de características conservadas. No se observan colecciones mediastínicas.

Impresión diagnóstica:
Ca esofágico operado. Ascenso gástrico. Ateromatosis aórtica.